TC DE TÓRAX
DESCRIPCIÓN DE HALLAZGOS: Vía aérea central permeable. No se observan focos de condensación. Han aparecido algunas áreas nodulares en vidrio esmerilado periféricas en lóbulo superior derecho. Leve enfisema centrolobulillar y paraseptal. Pequeños nódulos pulmonares de lóbulo superior derecho menores de 2 mm, con aspecto de impactación mucosa. Dos nódulos calcificados menores de 3 mm en los lóbulos superiores, benignos. No se observa derrame pleural ni neumotórax. Superficies pleurales sin alteraciones. Grandes vasos mediastínicos de trayecto y calibre normales. Leve ateromatosis parcialmente calcificada en aorta descendente. Corazón de tamaño normal. No se observa derrame pericárdico. Algunos linfonodos paratraqueales menores de 10 mm. Linfonodo retrocrural derecho de 7 mm, sin cambios. Cambios post quirúrgicos en esófago distal con esófago entero-anastomosis indemne, sin colecciones. No se observan alteraciones en el esqueleto óseo. Pequeño nódulo hipodenso tiroideo izquierdo de 8 mm.
IMPRESIÓN: Opacidades nodulares en vidrio esmerilado pulmonares derechas, posiblemente de origen inflamatorio - infeccioso. Adenopatía retrocrural derecha de similar tamaño. Leve ateromatosis aórtica. Enfisema pulmonar leve.